Tomografía computada de tórax
Descripción de hallazgos: Árbol traqueo-bronquial principal permeable. Pulmones adecuadamente insuflados. Foco de condensación en los segmentos superior, basal lateral y posterior del lóbulo inferior izquierdo. Otro foco de condensación de menor tamaño en el segmento anterior del lóbulo superior derecho. Nódulo pulmonar sólido de 4 mm en el segmento apical del lóbulo superior derecho entre paréntesis (imagen 63). Nódulo pulmonar sólido de 7 mm en la língula (imagen 204). Derrame pleural laminar izquierdo. Corazón de tamaño normal. Pericardio sin alteraciones. Grandes vasos mediastínicos de trayecto y calibre normales. No se observan linfonodos mediastínicos aumentados de tamaño. Esqueleto torácico sin lesiones. Nódulo suprarrenal izquierdo de 22 mm, de naturaleza indeterminada.
Impresión: Neumonía multifocal. Derrame pleural izquierdo laminar. Nódulo pulmonar sólido bilateral, de naturaleza indeterminada. Nódulo suprarrenal izquierdo que no es posible caracterizar en este examen solo con una fase contrastada.